Informe de TC de tórax
Hallazgos: Aorta torácica de calibre y trayecto conservados en todos sus segmentos. Medidas de la aorta: Segmento Medida (mm) Anillo valvular aórtico 28 x 29 x 29 Porción sinusal 31 Unión sino-tubular 28 Aorta ascendente proximal 28 Aorta ascendente distal 30 Arco aórtico transverso 26 Arco aórtico distal 25 Istmo 25 Aorta descendente 23 Aorta infradiafragmática 22 Tronco de la arteria pulmonar de 27mm de diámetro. Dilatación sacular del ápex del VI, identificando un área con ausencia de realce en el septo interventricular apical. No se evidencian signos de sobrecarga ventricular derecha. No se observan linfonodos mediastínicos aumentados de tamaño. Superficies pleurales y pericardio sin alteraciones. Árbol traqueo-bronquial principal permeable. Pulmones adecuadamente insuflados, sin imágenes de condensación ni nódulos. Leves cambios degenerativos de la columna dorsal. No se observan lesiones óseas traumáticas ni destructivas en el esqueleto torácico. Riñón izquierdo disminuido de tamaño y con retardo en la captación del medio contraste, identificando algunas áreas hipodensas sugerentes de infartos.
Impresión diagnóstica: Hallazgos que podrían corresponder a zona isquémica del septo interventricular apical con aparente dilatación aneurismática de VI. Signos de nefropatía crónica izquierda con áreas hipodensas sugerentes de infartos. Leve espondilosis dorsal.